TC de tórax

Hallazgos:
Engrosamiento parietal concéntrico de la aorta ascendente, arco aórtico, tronco braquiocefálico y aorta descendente, el cual presente realce tras la administración del medio de contraste. La arteria subclavia derecha sólo identificable en su segmento proximal, da emergencia a la arteria vertebral derecha, la cual se encuentra aumentada de calibre posiblemente por redistribución de flujo y a una colateral como rama terminal. La arteria carótida común derecha, carótida común izquierda y subclavia izquierda completamente ocluidas y de marcado menor calibre. Se observa by-pass arterial, el cual nace desde la aorta ascendente y comunica la arteria subclavia y carótida común izquierda, el cual se encuentra trombosado completamente. La aorta ascendente y descendente presenta placas de ateroma calcificadas. Estenosis de aorta descendente con un diámetro menor de 8,9 x 7,7 mm. Circulación colateral por pared torácica y arterias costales. Las medidas de la aorta torácica son las siguientes: Segmento Medida (mm) Anillo valvular aórtico 21 Porción sinusal 40 Unión sino-tubular 35 Aorta ascendente proximal 33 Arco aórtico transverso 27 Istmo 26 Aorta descendente Aorta descendente diámetro máximo (medido a nivel de T5): 28 Aorta descendente diámetro mínimo (medido a nivel de T9-10 9 Tronco de la arteria pulmonar de 23 mm de diámetro. Corazón de tamaño normal. Linfonodos mediastínicos de tamaño normal. Superficies pleurales y pericardio sin alteraciones. Árbol traqueo-bronquial principal permeable. Pulmones adecuadamente insuflados, sin imágenes de condensación ni nódulos. Esqueleto torácico sin lesiones. Suturas metálicas esternales.

Impresión diagnóstica:
Engrosamiento parietal concéntrico aórtico, con estenosis segmentaria de la aorta descendente y compromiso oclusivo de vasos supraaórticos, en concordancia con el diagnóstico de referencia. Trombosis completa de by-pass arterial izquierdo (debranching). Colaterales arteriales de pared torácica, mediastino y vertebral derecha. Ateromatosis aórtica.